TC DE TÓRAX
HALLAZGOS: Tráquea y bronquios principales permeables. Pulmones adecuadamente insuflados. Se observa un patrón en vidrio esmerilado nodular centro lobulillar a nivel del segmento posterior del lóbulo superior derecho, superior del lóbulo inferior derecho y ápico posterior del lóbulo superior izquierdo. Nódulos calcificados menores a 3 mm en el lóbulo superior izquierdo y lóbulo superior derecho. No se observan linfonodos mediastínicos ni hiliares aumentados de tamaño. Grandes vasos mediastínicos de calibre y trayecto conservado. El tronco de la arteria pulmonar mide 22 mm, la aorta ascendente mide 22 mm y la aorta descendente mide 17 mm de diámetro respectivamente. Se observa aumento de tamaño de linfonodos axilares en forma bilateral, llegando a medir hasta 16 mm a derecha. Tiroides normosituada de densidad y tamaño normal. Esqueleto óseo torácico sin alteraciones.
IMPRESIÓN: Opacidades bilaterales en vidrio esmerilado nodular centro lobulillar, según lo descrito, de carácter inespecífico. Puede estar en el contexto de alguna entidad de origen inflamatorio-infeccioso. Nódulos calcificados pulmonares menores a 3 mm., de aspecto benigno. Linfonodos axilares aumentados de tamaño en forma bilateral.